Tomografía computada de tórax
Hallazgos: Traquea y bronquios principales de calibre conservado y permeables. Numerosos linfonodos mediastínicos, en mediastino medio y anterior, el mayor de ellos en posición paraórtica de aproximadamente 3,5 cm de diámetro mayor. No se observa linfonodos mediastínicos paracardiacos aumentados de tamaño Aorta, arteria pulmonar y vasos supra-aórticos de calibre conservado y permeables. Cavidades cardíacas de tamaño normal. Parénquima pulmonar de adecuada densidad, sin focos de condensación. Pequeño nódulo calcificado menor de 3 mm en el segmento basal lateral del lóbulo inferior izquierdo. Linfonodos axilares izquierdos aumentados de tamaño.
Impresión diagnóstica: Adenopatías mediastínicas. Nódulo pulmonar izquierdo calcificado de aspecto benigno.